Tomografía computada de tórax
Hallazgos: Examen técnicamente adecuado, con buena opacificación de la arteria pulmonar y sus ramas. Se observa un defecto de llene endovascular del segmento lingular superior, compatible con trombo. Tronco de la arteria pulmonar de 22 mm de diámetro. Relación VD/VI < 1. Ambos valores en rango normal. Grandes vasos mediastínicos sin alteraciones. Linfonodo paraaórtico de 12 mm de diámetro mayor, de características tomográficas conservadas. Corazón de tamaño normal. Superficies pleurales y pericardio sin alteraciones. Árbol traqueo-bronquial principal permeable. Pulmones adecuadamente insuflados, condensaciones atelectásicas basales bilaterales. Esqueleto torácico sin lesiones. Severa esteatosis hepática.
Impresión diagnóstica: Tromboembolismo pulmonar de la arteria segmentaria lingular superior, sin signos de sobrecarga. Condensaciones atelectásicas basales bilaterales. Severa esteatosis hepática. Adenopatía paraórtica.